Hallazgos:
Artefacto de movimiento deteriora la calidad de la imagen. Vía aérea principal permeable. Focos de condensación periféricos en los segmentos basales posterior y lateral del lóbulo inferior derecho, asociado a otras pequeñas imágenes de condensación en los mismos segmentos y en el segmento posterior del lóbulo superior derecho de distribución peribroncovascular. Tenues opacidades parcheadas en vidrio esmerilado bilaterales, de predominio en lóbulos superiores y medio. Pequeño nódulo sólido de 3 mm del segmento lateral del lóbulo medio. No se observa derrame pleural. Corazón de tamaño normal. Grandes vasos mediastínicos de trayecto y calibre normal. No se observan linfonodos hiliares o mediastínicos aumentados de tamaño. Esqueleto torácico sin lesiones traumáticas ni destructivas.

Impresión:
Focos de condensación del lóbulo inferior derecho asociado a vidrio esmerilado parcheado bilateral de predominio superior, compatible con neumonía.